TC de tórax
Hallazgos: Traquea y bronquios permeables, de calibre normal. Parénquima pulmonar sin focos de condensación ni nódulos sospechosos. Granuloma calcificado en el pulmón izquierdo. Superficies pleurales normales, sin derrame. Aorta torácica de trayecto y calibre normal, con placas de calcio en el cayado. Aumento de calibre del tronco de la arteria pulmonar, mide 25 mm. Corazón de tamaño normal. Linfonodos hiliares y mediastínicos sin alteraciones. No se observan adenopatías cervicales inferiores, supraclaviculares, axilares. Bocio nodular con un nódulo de mayor tamaño en el lado izquierdo de 3,9 cm. No se identifican lesiones óseas.
Impresión: Examen sin hallazgos sugerentes de diseminación de su enfermedad en el tórax. Aumento de calibre del tronco de la arteria pulmonar. Bocio nodular.